Tomografía computada de tórax

Descripción de hallazgos:
Tráquea y bronquios principales permeables. Pulmones bien insuflados. En el segmento basal lateral del lóbulo inferior derecho, se ve un nódulo de 5 mm (imagen 100). En segmento lateral del lóbulo medio se ve un nódulo mal delimitado por broncograma en su interior de 5 mm (imagen 100). En el segmento posterior del lóbulo inferior izquierdo se ve un nodulo de 6 mm, imagen 91, en este mismo segmento se ven al menos dos nódulos de 4 mm cada uno (imagen 82, 87). Corazón y vasos del mediastino de calibre y trayecto normal. Abundante calcificación aórtica y coronaria. Minimo derrame pericárdico. Esófago torácico de características normales. Leve derrame pleural derecho.

Impresión:
Nódulos pulmonares de aspecto indeterminado. Ateromatosis aorto coronaria.